Informe de TC de tórax

Hallazgos:
Pulmones bien insuflados. Tráquea y bronquios principales permeables. No se identifican condensaciones. Persiste nódulo sólido en el segmento basal antero-medial del lóbulo inferior izquierdo, de similar tamaño que en estudio previo, mide 3 mm. Leve derrame pleural derecho, no evidente en examen anterior. No se observan engrosamientos pleurales ni alteraciones en el pericardio. Grandes vasos de calibre y trayecto conservados. Corazón de tamaño normal. Linfonodos mediastínicos menores de 10mm. Acuñamiento anterior de cuerpo vertebral T12, sin cambios. Signos de daño hepático crónico, asociado a esplenomegalia, ascitis y várices esofágicas Pequeña hernia hiatal por deslizamiento.

Impresión:
Nódulo sólido en lóbulo inferior izquierdo, sin cambios respecto a estudio previo. Leve derrame pleural derecho. Resto sin cambios que consignar.